Tomografía computada de tórax

Hallazgos:
Vía aérea principal permeable. No se observa focos de condensación. Opacidad nodular de márgenes parcialmente definidos en el segmento posterior del lóbulo superior derecho, contacta la pleura de la cisura mayor, mide 9 mm (imagen 100), no ha variado significativamente. Nódulo sólido de márgenes bien definidos en el segmento basal anteromedial del lóbulo inferior izquierdo de 8 mm (imagen 194), sin cambios significativos. Otros nódulos pequeños de 4 mm en el segmento posterior del lóbulo superior derecho (imágenes 108 y 121), de 3 mm en el segmento apicoposterior de lóbulo superior izquierdo (85) y de 4 mm en el segmento superior del lóbulo inferior izquierdo (123), sin cambios. Bandas atelectásicas bibasales. No se observa derrame pleural. Glándula tiroides aumentada de tamaño, con nódulos bilaterales, el mayor a izquierda. Grandes vasos mediastínicos permeables y de calibre normal. Calcificaciones parietales aórticas y en troncos supraaórticos. Corazón de tamaño normal. Calcificaciones en el anillo mitral y en arterias coronarias, no se observa derrame pericárdico. No se identificaron adenopatías ni lesiones óseas de carácter agresivo. Tornillo en cabeza humeral izquierda. Pequeña calcificación mamaria izquierda.

Impresión diagnóstica:
Nódulos pulmonares bilaterales de naturaleza indeterminada, estables. Ateromatosis aortocoronaria.